Tomografía computada de tórax

Hallazgos:
Vía aérea principal permeable. Divertículo traqueal posterolateral derecho de 16 mm, sin cambios respecto estudio previo. Bronquiectasias quísticas y varicosas de los lóbulos inferior derecho, medio y língula y en menor grado en LII. Estas últimas han aumentado discretamente con respecto a examen del 2015. Impactación mucosa de las bronquiectasias y bandas atelectásicas en lóbulos inferiores Area focal de enfisea en el segmento medial del LM y basal posterior del LID. Trazas de enfisema centrolobulillar. No se observa derrame pleural. Corazón de tamaño normal. Calcificaciones del plano valvular aórtico y de las arterias coronarias. No se observa derrame pericárdico. Ha aumentado la dilatación de la aorta ascendente, actualmente mide 41 mm. Calcificaciones parietales de la aorta. Tronco pulmonar de calibre conservado, mide 27 mm. Persiste dilatación de las arterias bronquiales. No se observan linfonodos aumentados de tamaño. Esqueleto torácico sin lesiones traumáticas ni destructivas. Pequeños focos de enostosis de la escápula derecha y de la cabeza humeral izquierda.

Impresión diagnóstica:
Bronquiectasias quísticas y varicosas bilaterales de acuerdo a lo descrito, asociadas a impactación mucosa y bandas atelectásicas Enfisema pulmonar. Aumento de la dilatación de la aorta ascendente. Ateromatosis aórtica. Esclerosis calcificada de la valvula aórtica. Dilatación de las arterias bronquiales.